Tomografía computada de tórax
Hallazgos: Vía aérea principal permeable. Persiste una opacidad nodular de 6 mm en segmento basal posterior de LII (imagen 123), peribronquial, de contornos parcialmente definidos, de similar diámetro que en tomografía del 29 de Mayo. Tenues imágenes peribronquiales basales derechas, sin cambios. No se observan focos de condensación, ni derrame pleural. Superficies pleurales y pericárdica sin alteraciones. Corazón de tamaño normal. Grandes vasos mediastínicos de trayecto y calibre normales. El tronco de la arteria pulmonar mide 25 mm. y la aorta ascendente mide 25 mm. No se observan linfonodos mediastínicos aumentados de tamaño. Esqueleto torácico sin lesiones destructivas. Reservorio de quimioterapia en pared torácica izquierda, con su extremo distal en vena braquiocefálica izquierda.
Impresión: Pequeña opacidad nodular basal izquierda, peribronquial, sin cambios significativos al comparar con estudio anterior.